Tomografía computada de tórax

Descripción de hallazgos:
Examen limitado por artefacto de movimiento lo que limita la visualización de las ramas subsegmentarias. Se obtiene una adecuada opacificación de la arteria pulmonar y sus ramas, no observándose imágenes endoluminales sugerentes de trombos. Tronco de la arteria pulmonar de calibre normal (2 cm). Arbol traqueo bronquial principal permeable, con tubo endotraqueal bien posicionado. Se observan algunas áreas con opacidad en vidrio esmerilado, fundamentalmente en los lóbulos superiores, medio y língula, que pudieran corresponder a focos de infección o distress respiratorio. Foco de condensación de segmento posterior y lateral del lóbulo inferior, asociado a derrame pleural leve bilateral. Atelectasia pasiva de segmentos basales del lóbulo inferior izquierdo. Grandes vasos mediastínicos de calibre y trayecto habitual. No se observan adenopatías mediastínicas mayores a 10 mm. Corazón de tamaño normal. No se observa derrame pericárdico. Sonda nasoenteral con extremo distal ubicado en estómago.

Impresión:
Examen negativo para tromboembolismo pulmonar. Foco de condensación basal derecho, asociado a derrame pleural bilateral. Las áreas en vidrio esmerilado pudieran estar en el contexto de focos de infección o distress respiratorio.